Descripción de hallazgos:
Examen limitado por artefacto de movimiento. Árbol traqueo bronquial principal permeable. Pulmones adecuadamente insuflados. Algunas imágenes de enfisema centroacinar en ambos campos pulmonares de predominio en lóbulos superiores. Tenue aumento atenuación en vidrio esmerilado, centrolobulillar en la regiones superiores y más homogéneo en las inferiores. Se observan áreas de baja atenuación en segmentos lingulares y basal medial del lóbulo inferior derecho, que aumentan en espiración lo que traduce atrapamiento aéreo. Nódulo poligonal de 6 mm en segmento medial del lóbulo medio (imagen 185). Opacidad lineal de 8mm adyacente a zona de enfisema en segmento apicoposterior del LSI (imagen 65). Atelectásia lineal en la língula y otra banda atelectásica en segmento anteromedial del LII. Superficies pleurales y pericardio sin alteraciones. Grandes vasos mediastínicos de trayecto y calibre normales. No se observan linfonodos mediastínicos aumentados de tamaño. Esqueleto torácico sin lesiones.

Impresión:
No se observan hallazgos sugerentes de una enfermedad neoplásica. Enfisema pulmonar. Opacidades con atenuación en vidrio esmerilado bilateral que sugieren una enfermedad bronquiolar - intersticial (RB-ILD) relacionada al tabaco. Signos de atrapamiento aéreo.